TC de tórax

Hallazgos:
Vía aérea principal permeable. Bronquiectasias varicosas en el segmento anterior del lóbulo superior derecho y en el segmento medial del lóbulo medio. Atelectasia parcial del lóbulo superior derecho. No se observa focos de condensación. Escasos nódulos pulmonares calcificados bilaterales. No se observa engrosamiento ni derrame pleural. Corazón de tamaño normal. Calcificaciones coronarias. Grandes vasos del mediastino de calibre normal. Ateromatosis aórtica parcialmente calcificada, con placa hipodensa ulcerada en el cayado, sin signos de disección. No se identifica linfonodos mediastínicos de 10 mm. Pequeña hernia hiatal por deslizamiento. Pequeños nódulos tiroideos hipodensos y un nódulo con calcificaciones en el istmo, de 12 mm. Esqueleto torácico sin lesiones traumáticas ni destructivas.

Impresión:
Bronquiectasias del lóbulo superior derecho y lóbulo medio. Atelectasia cicatricial del lóbulo superior derecho. Ateromatosis cálcica aorto-coronaria, con placa ulcerada en el cayado aórtico. Nódulos tiroideos. Pequeña hernia hiatal por deslizamiento.